INFORME DE TC DE TÓRAX

HALLAZGOS:
Defecto de llene endoluminal compatible con un trombo, en la región central de la arteria interlobar derecha con compromiso de algunas ramas segmentarias basales derechas. La arteria pulmonar mide 22 mm a nivel del tronco. No hay alteración de la relación VD/VI. Árbol traqueo-bronquial principal permeable. Persiste imagen aérea sugerente de divertículo en la pared postero lateral de la tráquea. Foco de vidrio esmerilado y relleno alveolar en el LID, de discreto menor extensión en comparación a examen anterior. Derrame pleural asociado sin cambios. Corazón de tamaño normal, pericardio sin alteraciones. Grandes vasos mediastínicos de trayecto y calibre normales. No se observan linfonodos mediastínicos aumentados de tamaño. Esqueleto torácico sin lesiones traumáticas ni infiltrativas evidentes. Vía venosa central supraclavia derecha, con extremo distal en vena cava inferior, sin cambios.

IMPRESIÓN:
Tromboembolismo pulmonar de aspecto reciente que compromete la arteria interlobar y algunas ramas segmentarias derechas, sin signos de sobrecarga de cavidades derechas. Foco de vidrio esmerilado y relleno alveolar en LID, de discreto menor tamaño. Derrame pleural derecho sin cambios significativos.